TC de tórax

Hallazgos:
Vía aérea principal permeable, con escasas secreciones en bronquio fuente izquierdo. No se observa focos de condensación. Nódulo pulmonar sólido subpleural entre 9 mm en el segmento basal posterior del lóbulo inferior derecho (imagen 143). Otros pequeños nódulos bilaterales predominantemente periféricos, no mayores de 5 mm. Banda atelectásica en el lóbulo superior izquierdo. No se observa neumotórax ni derrame pleural. Superficie pleural lisa. Grandes vasos mediastínicos de calibre normal. Escasas calcificaciones parietales aórticas. Corazón de tamaño normal. No se observa derrame pericárdico. Calcificaciones en arterias coronarias. No se observa adenopatías. Fracturas costales derechas del 2°al 7º arcos anteriores, con desarrollo de puentes óseos entre los segmentos óseos y sin desplazamiento significativo.

Impresión:
Fracturas costales derechas con signos de consolidación en evolución. Ateromatosis aortocoronaria.